TOMOGRAFÍA COMPUTADA DE TÓRAX

HALLAZGOS:
Examen técnicamente adecuado, con buena opacificación de la arteria pulmonar y sus ramas. Se observan defectos de llene endovasculares en arterias para segmentos superior y basal posterior del lóbulo inferior, segmento anterior del lóbulo superior derechos y subsegmentarias izquierdas compatibles con trombos. Opacidades pulmonares difusas, en vidrio esmerilado, de predominio perihiliar, asociado a múltiples nodulos redondeados, de hasta 5 mm, mayores a derecha y engrosamiento septal bilateral. Masa cavitada, en el segmento superior del lóbulo inferior izquierdo, redondeada, de 6,3 x 7,0 x 5,2 mm, asociada a derrame pleural ipsilateral. Numerosas adenopatias mediastínicas, de hasta 17 mm y conglomerado de adenopatías supraclaviculares izquierdas, de aspecto necrótico; asociado a extensa circulación colateral a izquierda sin lograr evidenciar trombosis evidente a este nivel. Tronco de la arteria pulmonar de 2.4 mm de diámetro. Relación VD/VI < 1. Grandes vasos mediastínicos sin alteraciones. Corazón de tamaño normal. Árbol traqueo-bronquial principal permeable. Leve derrame pericardico.

IMPRESIÓN DIAGNÓSTICA:
Tromboembolismo pulmonar bilateral. Adenopatías mediastínicas bilaterales y conglomerado de adenopatías supraclaviculares izquierdas, asociado a extensa circulación colateral. Masa pulmonar izquierda, asociada a múltiples nodulos con aspecto de implantes secundarios y derrame pleural ipsilateral. Leve derrame pericardico.